Informe de TC de tórax

Hallazgos:
IAM sin SDST, enfermedad de tronco, pendiente cardiocirugía. Hallazgos. Vía aérea principal permeable. No se observa focos de condensación ni nódulos de carácter sospechoso. Pequeños nódulos calcificados periféricos de los lóbulos inferiores y lóbulo superior izquierdo, benignos. Bandas atelectásicas bibasales. No se observa derrame pleural. Grandes vasos mediastínicos de calibre normal. No se observa placas de ateroma calcificadas en la aorta ascendente tubular, sólo una fina calcificación en la primera porción del arco. Corazón de tamaño normal, no se observa derrame pericárdico. Linfonodos mediastínicos de tamaño normal. Algunos linfonodos calcificados cervicales inferiores izquierdos. La distancia mínima entre la tabla interna del esternón y el pericardio es de aproximadamente 10 mm, medido a nivel del tercio distal del cuerpo. Sin lesiones óseas de carácter agresivo.

Impresión diagnóstica:
Mínima ateromatosis aórtica. Bandas atelectásicas bibasales.